Hallazgos: Vía aérea principal permeable. Tráquea dilatada. Secuelas de traqueostomía. Han disminuido significativamente los focos de condensación periféricos bilaterales y el vidrio esmerilado, persisten algunas condensaciones en las regiones posterolaterales de los lóbulos superiores y en la base derecha. Opacidades reticulares y parenquimatosas gruesas bilaterales periféricas bilaterales de predominio basal, asociadas a bronquiectasias y bronquiolectasias, las bronquiectasias no han variado significativamente respecto a examen previo, mientras que las bronquiolectasias han aparecido en zonas donde previamente había focos neumónicos. No se observa panalización. Leve enfisema pulmonar centrolobulillar. No se observa derrame pleural. Neumotórax leve bilateral. Imágenes quísticas de pared fina apicales extrapulmonares derechas de hasta 37 mm, sin cambios, ha aparecido otra imagen similar en relación al segmento lateral del lóbulo medio. Mínimo neumomediastino, significativamente menor que en examen previo. Grandes vasos mediastínicos de calibre normal. Calcificaciones parietales aórticas. Corazón de tamaño normal, calcificaciones coronarias. No se observa derrame pericárdico. No se observan linfonodos mayores de 10 mm. Sin lesiones óseas de carácter agresivo, cambios degenerativos vertebrales, mayores en columna cervical. Nódulo exofítico hipodenso renal izquierdo de 43 mm, de aspecto quístico.
Impresión diagnóstica: Resolución significativa de la neumonía multifocal conocida, que ha evolucionado a cambios fibróticos pulmonares. Neumotórax leve bilateral, conocido. Disminución del neumomediastino. El resto del examen sin nuevos hallazgos relevantes que consignar.